TC de tórax
Hallazgos: Árbol tráqueo-bronquial principal permeable. Grandes vasos mediastínicos de trayecto y calibre normal, con algunas calcificaciones parietales en arco aórtico. Patrón reticular intralobulillar bilateral asociado a bronquiolectasias por tracción y opacidades en vidrio esmerilado, de predominio periférico y basal, sin cambios significativos en comparación a examen previo. Nódulo calcificado en segmento basal anterior del LID, sin cambios. No se observa derrame pleural. Linfonodos mediastínicos menores a 10 mm. de diámetro menor. Corazón de tamaño normal. Signos de daño hepático crónico asociado a esplenomegalia y circulación colateral, ya descritos en examen previo.
Impresión: Enfermedad pulmonar intersticial compatible con NSIP, sin variación significativa en comparación a examen previo. Signos de daño hepático crónico asociado a circulación colateral, sin cambios.